TC de tórax
Hallazgos: Tubo endotraqueal en posición adecuada. Sonda enteral avanzada hasta estómago. Línea venosa insinuándose en aurícula derecha. Arbol tráqueo bronquial principal permeable. Bandas atelectásicas en ambos lóbulos inferiores. Derrame pleural laminar en ambas bases. Cámaras cardíacas aumentadas de tamaño. No se observa linfonodos mediastínicos aumentados de tamaño. Fracturas costales bilaterales con callo óseo.